Descripción de hallazgos:
Cáncer de colon operado, seguimiento. Se cuenta con examen de julio de 2018. Hallazgos. Vía aérea principal permeable. Dilatación bronquial cilíndrica en lóbulo medio y lóbulos inferiores, mayor a derecha. Impactaciones mucosas en el lóbulo medio. No se observa focos de condensación. Engrosamientos pleuroparenquimatosos posterolaterales bilaterales en los lóbulos superiores y segmentos superiores de los lóbulos inferiores, estables. Nódulo de 4 mm en el segmento apical del lóbulo superior derecho (imagen 60) y de 5 mm en el segmento anterior del mismo lóbulo (105), sin cambios. No han aparecido otros nódulos. Patrón de atenuación en mosaico pulmonar bilateral, también de predominio derecha. No se observa derrame pleural. Nódulos hipodensos tiroideos bilaterales. Grandes vasos mediastínicos permeables y de calibre conservado. Corazón de tamaño normal, no se observa derrame pericárdico. Linfonodo paracardíaco derecho de 6 mm, también sin cambios. Mínima dilatación de arterias intercostales y bronquiales derechas. Sin lesiones óseas de carácter destructivo. Pequeñas imágenes hipodensas en algunos cuerpos vertebrales, de márgenes escleróticos.

Impresión:
Sin evidencia de diseminación secundaria. Signos de enfermedad de la vía aérea pequeña y bronquiectasias bilaterales. Nódulos tiroideos.